TC DE TÓRAX

DESCRIPCIÓN DE HALLAZGOS:
Se observa densidades reticulares intralobulillares bilaterales, de distribución periférica, mayor en las bases, asociadas en algunas áreas a bronquiolectasias por tracción lo que indica fibrosis. No se observa focos de condensación. No se observan nódulos pulmonares. El árbol traqueo bronquial principal se observa permeable. No se observan linfonodos mediastínicos aumentados de tamaño. En mediastino anterior se observa una imagen redondeada, de aproximadamente 2 cm de diámetro antero posterior y 1.8 cm de diámetro transverso, con densidad de partes blandas. No se observan linfonodos mediastínicos mayores de 10 mm de diámetro. Abundantes placas calcificadas en las paredes aórticas. Calcificaciones en arterias coronarias. Cámaras cardíacas de tamaño normal.

IMPRESIÓN:
Enfermedad pulmonar difusa, con elementos de fibrosis. Por sus características puede corresponder a una neumonia intersticial no específica (variedad fibrosa). Nódulo del mediastino anterior, posiblemente timoma. Ateromatosis cálcica aórtica y coronaria.